Informe de TC de tórax
Hallazgos: Examen técnicamente adecuado, con buena opacificación de la arteria pulmonar y sus ramas. No se observan defectos de llene en el árbol arterial pulmonar compatibles con trombos. Tronco de la arteria pulmonar de 19 mm de diámetro. Cámaras cardíacas de tamaño conservado, con relación VD / VI menor a 1. Pericardio sin alteraciones. Árbol traqueobronquial principal permeable. No se observan imágenes de condensaciones ni nódulos sospechosos. Tampoco derrame pleural. Nódulo calcificado en segmento basal lateral del lóbulo inferior izquierdo, sin cambios en su tamaño o morfología. No se observan adenopatías mediastínicas, hiliares o axilares. Estructura ósea sin lesiones de aspecto agresivo.
Impresión: Examen sin evidencias de tromboembolismo pulmonar. El resto del estudio, sin hallazgos patológicos específicos.